DESCRIPCIÓN DE HALLAZGOS:
Árbol tráqueo-bronquial principal permeable. No se observa imágenes de condensación. Algunos nódulos pulmonares bilaterales menores de 4 mm. No se observa derrame pleural. Grandes vasos mediastínicos de trayecto y calibre normales, con extensas placas de ateroma parietales aórticas, algunas hipodensas de superficie irregular en aorta descendente. Corazón de tamaño normal. Calcificaciones en arterias coronarias. No se observa linfonodos mediastínicos aumentados de tamaño.

IMPRESIÓN:
Pequeños nódulos pulmonares de naturaleza indeterminada. Ateromatosis aórtica y de arterias coronarias, con placas de aspecto vulnerable en aorta descendente.